Informe de TC de tórax

Hallazgos:
Vía aérea principal permeable. Persiste el engrosamiento de las paredes bronquiales, principalmente en los lóbulos inferiores, con tapones mucosos. En relación a la banda pleuroparenquimatosa del lóbulo inferior derecho descrita en estudios previos, ha aumentado de tamaño una condensación nodular de aproximadamente 30 mm. Persisten algunos nódulos centrolobulillares bibasales de similar distribución. Atelectasias subsegmentarias bibasales y del lóbulo medio. Persiste la opacidad nodular en vidrio esmerilado de 9 mm (imagen 135) en el segmento anterior del lóbulo superior derecho, de similar tamaño que en estudio previo. Se ha agregado una opacidad nodular sólida retráctil de bordes irregulares de 16 mm (imagen 115) en el segmento superior del LID. No se identifica derrame pleural ni pericárdico. Grandes vasos mediastínicos de trayecto y calibre conservados. Corazón de tamaño normal. Linfonodos mediastínicos menores de 10 mm. Reservorio de quimioterapia en región pectoral izquierda con catéter con extremo en vena cava superior. Persiste alteración difusa de la densidad del esqueleto torácico, con algunas áreas osteolíticas, destacando una lesión lítica con componente de partes blandas en el 3º arco costal anterior derecho de leve mayor tamaño que ahora muestra un rango de fractura sin desplazamiento significativo. Persisten sin cambios significativos los múltiples aplastamientos vertebrales, agregándose el cuerpo de T11 en control actual. Fractura de aspecto antiguo del cuerpo del esternón, sin cambios significativos. Cemento en cuerpos vertebrales dorsales medios. Imágenes quísticas hepáticas.

Impresión:
Condensación nodular del lóbulo inferior derecho, de mayor tamaño. Signos inflamatorios de la vía aérea. Opacidad nodular focal de reciente aparición en el lóbulo inferior derecho. Nódulo en vidrio esmerilado persistente en el lóbulo medio, sin cambios. Compromiso óseo difuso, con aumento de tamaño y fractura de lesión del tercer arco costal anterior derecho, aplastamiento del cuerpo vertebral T11 y estabilidad de las restantes lesiones.